INFORME DE TC DE TÓRAX
HALLAZGOS: Árbol tráqueo bronquial principal permeable, con una pequeña secreción en la pared posterior de la tráquea a nivel de la emergencia de los arcos supra aórticos. Pequeño nódulo pulmonar sólido de 2 mm en el segmento posterior del lóbulo superior derecho. Opacidades nodulares en vidrio esmerilado en el lóbulo inferior izquierdo, predominando en el segmento superior. No se observan imágenes de condensación ni derrame pleural. No se observa linfonodos mediastínicos aumentados de tamaño. Grandes vasos mediastínicos de calibre normal, la aorta ascendente mide 30 mm y el tronco de la arteria pulmonar mide 25 mm. Corazón de tamaño normal. Superficies pleural pericárdicas de aspecto normal. Pequeños cálculos puntiformes caliciarios del riñón derecho, no obstructivos.
IMPRESIÓN DIAGNÓSTICA: Opacidades en vidrio esmerilado en el lóbulo inferior izquierdo, posiblemente de naturaleza inflamatoria. Se sugiere controlar. Pequeño nódulo pulmonar derecho, de aspecto indeterminado. Microlitiasis renal derecha no obstructiva.